Tomografía computada de tórax
Descripción de hallazgos: Árbol tráqueo bronquial principal permeable, con leve engrosamiento de las paredes bronquiales, de predominio hacia ambos lóbulos inferiores, con tapón mucoso en bronquio segmentario del lóbulo inferior izquierdo. Dilataciones bronquiales apicales derechas, de aspecto residual. Bandas cicatriciales en el lóbulo superior izquierdo asociado a dilatación bronquial.. En los lóbulos superiores se identifican nódulos pequeños, todos menores a 5 mm, más numerosos en el lóbulo superior derecho Pequeño foco de atelectasia en el lóbulo medio, hacia el segmento lateral.. No se observa derrame pleural. Corazón de tamaño normal. Pericardio sin alteraciones. Grandes vasos mediastínicos de calibre y trayecto conservado. Ateromatosis aórtica, con placas irregulares e hipodensas, de aspecto complejo en aorta descendente. En los vasos supra aórtico existe una placa que determina una estenosis de aproximadamente un 50% en el nacimiento de la arteria carótida común izquierda. Adenopatía paratraqueal alta derecha de hasta 11 mm. No se observan lesiones óseas traumáticas ni destructivas del esqueleto óseo torácico.
Impresión: Bandas cicatriciales en el lóbulo superior izquierdo asociado a dilatación bronquial. Pequeño foco de atelectasia en el lóbulo medio. Pequeños nódulos apicales, todos menores a 5 mm, inespecíficos, posiblemente de origen granulomatoso. Ateromatosis aórtica, determinando una estenosis de aproximadamente un 50% en el segmento proximal de carótida común izquierda.